HALLAZGOS: Tráquea y bronquios permeables, de calibre conservado. Derrame pleural bilateral leve, simétrico, con densidad en rango líquido asociado a atelectasia y condensación en lóbulos inferiores. Grandes vasos mediastínicos de trayecto y calibre conservado. Corazón de tamaño normal. Cambios post-cirugía de re-vascularización miocárdica. Válvula mitral protésica. Leve derrame pericárdico. En la región retro-esternal no se observan colecciones ni burbujas aéreas que sugieran una mediastinitis. Dehiscencia en el manubrio esternal asociado a cambios inflamatorios adyacentes. No se observa destrucción cortical o alteración de la estructura de la esponjosa. No hay colecciones a este nivel. Burbujas aéreas superficiales en la dermis. Cambios inflamatorios en la región adyacente a la esternotomía. El cuerpo esternal no presenta evidencias de dehiscencia y no hay alteraciones de la cortical o reacción perióstica asociada.
IMPRESIÓN DIAGNÓSTICA: Cambios post-cirugía re-vascularización miocárdica. Leve derrame pericárdico. Dehiscencia de sutura en el manubrio esternal. Cambios inflamatorios superficiales en la región esternal. Derrame pleural bilateral y condensación con atelectasia en lóbulos inferiores.